HALLAZGOS:
Árbol tráqueo-bronquial principal permeable. No se observa imágenes de condensación. Pequeños nódulos sólidos menores de 3 mm en lóbulos superiores, benignos. Superficies pleural y pericárdicas sin alteraciones. Linfonodos paraesofágicos inferiores, sin cambios significativos, miden hasta 10 mm. Corazón de tamaño normal. Grandes vasos mediastínicos de calibre y trayecto conservado. Tejido tímico en mediastino anterior sin variaciones significativas. No se observa lesiones óseas destructivas del esqueleto torácico.

IMPRESIÓN DIAGNÓSTICA:
Examen sin hallazgos sugerentes de diseminación de su enfermedad.